INFORME DE TC DE TÓRAX

HALLAZGOS:
Árbol traqueo-bronquial principal permeable. Parénquima pulmonar sin imágenes de condensación ni nódulos mayores de 4 mm. Quiste pulmonar derecho de en el segmento posterior del LSD 5 mm. Corazón de tamaño normal. No se observa derrame pericárdico. Grandes vasos mediastínicos de trayecto y calibre normales No se observan linfonodos mediastínicos aumentados de tamaño. No se observa derrame pleural. Esqueleto torácico sin lesiones óseas traumaticas ni destructivas. Nefrolitiasis derecha no obstructiva de 3 mm.

IMPRESIÓN:
Examen sin evidencias de lesión traumática torácica. Nefrolitiasis derecha no obstructiva de 3 mm.